Tomografía computada de tórax

Hallazgos:
Aorta torácica permeable. No se observa flap de disección ni hematoma parietal. Placas de ateroma parcialmente calcificadas en arco aórtico y aorta descendente. Dilatación de la aorta ascendente, mide 42 mm, en examen previo de 2016 medía 37 mm. Ha disminuido significativamente el engrosamiento parietal concéntrico del arco aórtico y aorta descendente proximal (2,2 mm versus 3,6 mm en 2015), persiste un discreto engrosamiento circunferencial parietal del origen del tronco arterial braquiocefálico derecho. No se observa cambios inflamatorios del tejido adiposo periaórtico. Troncos supraaórticos elongados, dilatación del tronco arterial braquiocefálico derecho, estable. Origen de las arterias coronarias y troncos supraaórticos permeables. Tronco arterial pulmonar de calibre normal, no se observa trombos en sus ramas principales. Corazón con discreta dilatación de las aurículas. No se observa derrame pericárdico. Calcificaciones en arterias coronarias. No se identifica adenopatías ni derrame pleural. Vía aérea principal permeable. No se observa focos de condensación ni nódulos de carácter sospechoso. Sin lesiones óseas de carácter agresivo.

Impresión:
Control de arteritis de grandes vasos, con significativa disminución del engrosamiento parietal y mayor dilatación de la aorta ascendente. Dilatación del tronco arterial braquiocefálico derecho proximal, estable. Ateromatosis aortocoronaria.